Hallazgos: Adecuada expansión de ambos campos pulmonares. El parénquima pulmonar es de densidad conservada, no evidenciando focos de condensación ni masas. Múltiples pequeños nódulos de distribución al azar bilaterales preferentemente en ambos lóbulos superiores. Nódulo sólido de 7 mm subpleural en el segmento apical del lóbulo superior derecho. Otros dos nódulos de 3 mm cada uno en el segmento apical del lóbulo superior derecho. Opacidades lineales que pueden corresponder a lesiones cicatriciales o atelectasias subsegmentarias. Bronquioloectasias aisladas en los segmentos posteriores de ambos lóbulos inferiores. No se observa derrame pleural ni neumotórax. Tráquea y bronquios principales de calibre y trayecto conservados. Leve dilatación de la aorta ascendente la que alcanza los 4 cm con gruesas calcificaciones parietales a nivel del cayado. Arteria pulmonar principal de calibre conservado. Las ramas principales son prominentes. Marcapaso en región pectoral izquierda con electrodo en ventrículo derecho. No se observan linfonodos mediastínicos mayores de 10 mm. Leve cardiomegalia global con calcificaciones en la válvula aórtica y las arterias coronarias. Los cortes altos de abdomen demuestran imagen quística de 4,2 cm en el polo superior del riñón derecho.
Impresión: Múltiples nodulillos de distribución al azar en ambos lóbulos superiores sugerente de silicosis. Nódulos pulmonares derechos de naturaleza indeterminada. Se sugiere control Ateromatosis aórtica y de arterias coronarias. Calcificaciones valvulares aórticas y leve dilatación de aorta ascendente que sugiere algún grado de estenosis valvular. Quiste renal derecho.